Informe de TC de tórax
Hallazgos: Vía aérea principal permeable. Bronquiectasias quísticas y cilíndricas en el segmento apical de LSD. Signos de disminución de volumen del LSD, asociado a algunas bandas parenquimatosas y nódulos calcificados, de aspecto secuelar. También hay pequeños nódulos calcificados en LSI. Enfisema paraseptal y centrolobulillar bilateral moderado. No se observa focos de condensación ni nódulos sospechosos. No se observa derrame pleural. La aorta ascendente mide 41 mm de diámetro. Placas de ateroma mixtas parietales aórticas y en troncos supraaórticos. Corazón aumentado de tamaño, a expensas del VI. Calcificaciones de arterias coronarias. Linfonodos mediastínicos de tamaño normal. Tiroides aumentada de tamaño, especialmente el LD. Cálculos en el lumen vesicular. Nódulo suprarrenal izquierdo bien definido de 47 mm, 15 UH. Acuñamiento anterior de los cuerpos vertebrales T3 y T11.
Impresión: Bronquiectasias y cambios de aspecto secuelar en el LSD. Enfisema pulmonar. Leve dilatación de aorta ascendente. Ateromatosis aortocoronaria. Dilatación ventricular izquierda. Colelitiasis. Nódulo suprarrenal izquierdo de naturaleza indeterminada.